Informe de TC de tórax

Hallazgos:
Examen técnicamente adecuado, buena opacificación de la arteria pulmonar y sus ramas. Persiste defecto de llene central parcialmente oclusivo en rama subsegmentaria basal anterior del lóbulo inferior derecho, de similar extensión y tamaño. No han aparecido nuevos defectos de llene. El tronco de la arteria pulmonar mide 26 mm. Cámaras cardíacas de tamaño conservado, con relación VD/VI <1. Calcificaciones coronarias. Pericardio fino. Restantes grandes vasos mediastínicos de trayecto calibre habitual. Ateromatosis aórtica y supraórtico. No es caracterizable el trombo de la vena cava debido a la fase angiográfica de este estudio. Se ha retirado el catéter epicutáneo derecho. Catéter epicutáneo izquierdo con extremo distal en vena cava superior. Reservorio de quimioterapia en la región pectoral derecha con extremo distal en vena cava superior. Adenopatía retrotraqueal, mediastínicas e hiliares de similar tamaño. Ha aumentado del derrame pleural bilateral, actualmente moderado y mayor a derecha. Árbol traqueobronquial principal permeable. Mayor extensión y densidad de las opacidades en vidrio esmerilado y de los focos de condensación, principalmente en lóbulos superiores, asociadas a dilataciones bronquiales y retículo periférico. Enfisema pulmonar estable. Resto del estudio sin cambios.

Impresión diagnóstica:
Persiste el trombo subsegmentario inferior derecho de similar extensión y sin signos de sobrecarga derecha. Moderado derrame pleural bilateral, de mayor cuantía. Mayor extensión y densidad de los focos neumónicos bilaterales, predominantemente en lóbulos superiores. Resto del estudio sin cambios significativos consignar.